Descripción de hallazgos:
Árbol traqueobronquial principal permeable, con engrosamiento parietal y algunos focos de impactación mucosa. Opacidades nodulares peribronquiales en el lóbulo medio. Pequeño foco atelectásico periférico en el segmento anterior del lóbulo superior derecho. Algunas bandas atelectásicas subsegmentarias bilaterales. Escasas opacidades en vidrio esmerilado inespecíficas, con mayor probabilidad inflamatorias. No se identifican focos de condensación. No se observa derrame pleural ni pericárdico. Corazón de tamaño normal. Grandes vasos mediastínicos de trayecto y calibre normal. No se observan linfonodos mediastínicos aumentado de tamaño. Timo de tamaño normal para la edad del paciente. No se identifican lesiones óseas en el tórax.

Impresión diagnóstica:
Signos inflamatorios de la vía aérea, caracterizado por engrosamiento bronquial y focos de impactación mucosa. Algunas opacidades en vidrio esmerilado parcheadas, de aspecto inflamatorio.